Informe de TC de tórax

Hallazgos:
Árbol tráqueo-bronquial principal permeable. Pulmones bien insuflados, sin imágenes de condensación Pequeños nódulos de 2 mm, uno en lóbulo superior y dos en lóbulo medio. Nódulo de 4 mm en segmento ápico posterior del lóbulo superior izquierdo. Granulomas calcificados en segmentos basales del lóbulo inferior derecho. No se observa derrame pleural. No se observa linfonodos mediastínicos aumentados de tamaño. Grandes vasos mediastínicos de trayecto y calibre normal. Placas ateromatosas calcificadas aorto coronarias y calcificación de la válvula aórtica. Corazón de tamaño normal. Tiroides de estructura heterogenea.

Impresión:
Pequeños nódulos pulmonares de naturaleza indeterminada, que posiblemente correspondan a granulomas. Ateromatosis aorto coronaria